INFORME DE TC DE TÓRAX
HALLAZGOS: Examen técnicamente adecuado, con buena opacificación de la arteria pulmonar y sus ramas, con artefacto de movimiento respiratorio lo que limita la interpretación del examen. No se observan defectos de llene en el árbol arterial pulmonar compatibles con trombos. Tronco de la arteria pulmonar de 35 mm de diámetro. Cámaras cardiacas de tamaño conservado, con relación VD/VI < 1. Calcificaciones en arterias coronarias. Grandes vasos mediastínicos de configuración habitual, con ateromatosis aortica y de vasos supraaórticos. No se observan linfonodos mediastínicos aumentados de tamaño. Pericardio sin alteraciones. Derrame pleural bilateral leve a derecha y laminar a izquierda. Árbol traqueo-bronquial principal permeable. Pulmones poco insuflados. Engrosamiento septal liso de predominio en zonas basales, asociado a focos parcheados de consolidación y vidrio esmerilado. Atelectasias subsegmentarias en LM, língula y segmentos basales posteriores. Significativa elevación del hemidiafragma derecho. No se identifica nódulos sospechosos. Esqueleto torácico sin lesiones infiltrativas evidentes.
IMPRESIÓN: Examen sin evidencias de tromboembolismo pulmonar. Signos de edema pulmonar intersticial asociado a escaso derrame pleural bilateral. Pequeñas consolidaciones parenquimatosas parcheadas de aspecto inflamatorio - Infeccioso. Signos de hipertensión pulmonar.